Hallazgos: Vía aérea central permeable. Parénquima pulmonar adecuadamente insuflado, presentando atenuación no homogénea en mosaico. No observo masas, o nódulos pulmonares sospechosos de lesión secundaria. Nódulo en vidrio esmerilado puro de lóbulo superior izquierdo de 5 mm (imagen 34). Superficies pleurales, pericardio sin alteraciones. Corazón aumentado de tamaño, presenta marcada hipertrofia del septo (30 mm). Reservorio pared torácica superior izquierda con extremo de catéter en vena cava superior. No hay adenopatías hiliares ni mediastínicas. No se demostró lesión ósea destructiva.
Impresión diagnóstica: Sin evidencia de diseminación torácica. Signos de miocardiopatía hipertrófica. Los hallazgos sugerentes de patología de vía aérea pequeña (atenuación pulmonar en mosaico). Pequeño nódulo pulmonar sub sólido de naturaleza indeterminada, se sugiere controlar.